TC DE TÓRAX
ANTECEDENTES: Obs nódulo calcificado apical derecho.
DESCRIPCIÓN DE HALLAZGOS: Tráquea y bronquios permeables. El nódulo visible en la radiografía corresponde a un granuloma calcificado del lóbulo superior que mide 4 mm. Además se observa un nódulo de 6 mm en este mismo segmento, de contorno bien delimitado, inespecífico (Imagen 115). No se observan focos de condensación. Superficies pleurales normales, sin engrosamientos o derrame. Aorta torácica y arteria pulmonar de calibre conservado. Corazón de tamaño normal. No se observan adenopatías hiliares o mediastínicas. Linfonodos cervicales inferiores y axilares normales. Estructura ósea sin lesiones.
IMPRESIÓN DIAGNÓSTICA: Pequeño nódulo pulmonar derecho inespecífico.